HALLAZGOS: Árbol traqueo bronquial principal permeable. Tubo endotraqueal a 24 mm de la carina, en situación más baja. Sonda enteral avanzada infradiafragmática. Persisten los focos de condensación en ambos lóbulos inferiores y algunas opacidades centrolobulillares bilaterales. Han aparecido pequeños focos de condensación en la língula e imágenes de relleno alveolar en lóbulo medio. Han aumentado las atelectasias en ambos lóbulos inferiores asi como el derrame pleural bilateral, siendo actualmente moderado a derecha y aún leve a izquerda. Corazón de tamaño normal. Grandes vasos mediastínicos de calibre conservado. Ateromatosis calcificada aórtica. Adenopatía paratraqueal inferior izquierda, sin cambios. Catéter yugular derecho con extremo distal en vena cava superior. Catéter central izquierdo también insinuado en vena cava superior. Resto del estudio sin cambios.
IMPRESIÓN: Persisten los focos de condensación en lóbulos inferiores. Se han agregado pequeños focos de condensación en língula e imágenes de relleno alveolar en lóbulo medio. Aumento del derrame pleural bilateral y del componente atelectásico de ambos lóbulos inferiores, siendo al menos moderado el derrame a derecha. Resto sin cambios.